INFORME DE TC DE TÓRAX
ANTECEDENTES: Obs tromboembolismo pulmonar.
HALLAZGOS: En el territorio vascular pulmonar no se observan defectos de llene que sugieran trombos. El tronco de la arteria pulmonar es de calibre normal. Corazón de tamaño normal. La relación VD - VI es menor de 1. Aorta torácica trayecto y calibre conservado con placas de ateroma parietales, no complicadas. Corazón de tamaño normal. No se observan linfonodos mediastínicos o hiliares aumentados de tamaño. Tráquea y bronquios permeables, de calibre conservado. Bandas atelectásicas basales bilaterales. Superficies pleurales normales, sin derrame. No se observan lesiones óseas.
IMPRESIÓN: Examen sin hallazgos sugerentes de tromboembolismo pulmonar. Atelectasias basales bilaterales. Aterosclerosis aórtica.